Informe de TC de tórax
Hallazgos: Vía aérea principal permeable, engrosamiento difuso de las paredes bronquiales. Leve enfisema pulmonar paraseptal. Opacidades reticulares subpleurales bilaterales de predominio basal, con aisladas bronquiolectasias por tracción, sin panalización. Nódulo pulmonar sólido de 7 mm en el segmento apical del lóbulo superior derecho (101), nódulo subpleural de 5 mm en el segmento anterior del lóbulo superior derecho (171) y subpleural de 3 mm en el segmento lateral del lóbulo medio (198). Otros nódulos cisurales, aspecto de linfonodos intrapulmonares. No se observa derrame pleural. Grandes vasos mediastínicos permeables y de calibre normal, placas de ateroma calcificadas y no calcificadas aórticas y en troncos supraaórticos. Corazón de tamaño normal, calcificaciones en arterias coronarias, no se observa derrame pericárdico. No se identificaron adenopatías ni lesiones óseas de carácter agresivo.
Impresión diagnóstica: Pequeños nódulos pulmonares derechos, de naturaleza indeterminada. Enfermedad pulmonar intersticial con patrón indeterminado para neumonía intersticial usual. Enfisema pulmonar. Ateromatosis aortocoronaria.